TOMOGRAFÍA COMPUTADA DE TÓRAX

ANTECEDENTES:
Neoplasia de páncreas. Etapificación.

DESCRIPCIÓN DE HALLAZGOS:
Tráquea y bronquios permeables. No se observan focos de condensación. Pequeña opacidad nodular en el lóbulo medio de 4 mm (imagen 151). Pequeños granulomas calcificados. Leve y tenue aumento atenuación en vidrio esmerilado en el lóbulo inferior derecho inespecífico. Se pleurales normales. Aorta torácica y arteria pulmonar de calibre conservado. Corazón de tamaño normal. Linfonodos hiliares mediastínicos sin alteraciones. Tiroides de estructura heterogénea con un nódulo del lóbulo izquierdo de 18 mm. Estructura ósea con visible sin lesiones destructivas o infiltrativas.

IMPRESIÓN:
Examen sin hallazgos sugerentes de diseminación en el tórax. Nódulo tiroideo izquierdo.